Informe de TC de tórax
Descripción de hallazgos: Vía aérea principal permeable. No se observa focos de condensación ni nódulos pulmonares de carácter sospechoso. Pequeño nódulo calcificado basal izquierdo, benigno. Opacidades en banda en lóbulo medio y língula, de aspecto atelectásico. Superficie pleural lisa, sin derrame. Grandes vasos mediastínicos de calibre normal, permeables. No se identificaron adenopatías. No se observa lesiones óseas de carácter agresivo. Pequeña hernia hiatal por deslizamiento. Corazón de tamaño normal. No se observa derrame pericárdico. Contenido denso en el lumen vesicular.
Impresión diagnóstica: Pequeña hernia hiatal. Contenido en vesícula biliar, que se sugiere caracterizar con ultrasonido.